TC de tórax

Hallazgos:
Árbol traqueo-bronquial principal permeable. Leve enfisema centrolobulillar de predominio en lóbulos superiores. No se observan imágenes de condensación. Han desaparecido las imágenes en vidrio esmerilado descritas previamente y apareció una nueva imagen, mal delimitada, en vidrio esmerilado en el segmento superior del lóbulo inferior derecho. Superficies pleurales y pericardio sin alteraciones. Corazón de tamaño normal. Grandes vasos mediastínicos de trayecto y calibre normales. La aorta ascendente mide 27 mm y la descendente 24 mm, presenta pequeña placa ateromatosa calcificada en el arco. El tronco de la arteria pulmonar mide 25 mm. No se observan linfonodos mediastínicos aumentados de tamaño. Pequeña hernia hiatal. Esqueleto torácico sin lesiones.

Impresión:
Examen sin hallazgos de diseminación de enfermedad de base. Enfisema pulmonar. Pequeña área de vidrio esmerilado de posible origen inflamatorio - infeccioso. Ateromatosis aórtica Hernia hiatal